HALLAZGOS:
Ha desaparecido el nódulo del segmento basal posterior del lóbulo inferior derecho pesquisado en tomografía de abdomen. Pequeña banda de atenuación en vidrio esmerilado en el segmento apico posterior del lóbulo superior izquierdo de aspecto residual. Pequeña opacidad focal en el segmento anterior del lobulo superior izquierdo y otra en el segmento superior del lobulo inferior izquierdo, de aspecto inespecifico. El árbol traqueo bronquial principal se observa permeable. Las estructuras vasculares mediastínicas no presentan alteraciones salvo algunas placas calcificadas en las paredes aórticas. El tronco de la arteria pulmonar se observa discretamente dilatada (3,2 mm.). Cámaras cardíacas de tamaño normal. No se observa derrame pleural. No se observa linfonodos mediastínicos aumentados de tamaño.